TC DE TÓRAX

HALLAZGOS:
Árbol traqueo-bronquial principal permeable. Leve engrosamiento de las paredes bronquiales en ambos lóbulos inferiores. Foco de condensación que compromete los segmentos basal posterior y lateral del lóbulo inferior derecho. Banda atelectásica basal izquierda. No se observan nódulos sospechosos. Mínimo derrame pleural derecho. No se identifica derrame pleural izquierdo. Pericardio sin alteraciones. Corazón de tamaño normal. Tronco de la arteria pulmonar levemente aumentada de calibre, mide 32 mm. El resto de los grandes vasos mediastínicos de trayecto y calibre normales. Ateromatosis cálcica de troncos supraaórticos, arco aórtico y aorta descendente. Ateromatosis de arterias coronarias. No se observan linfonodos mediastínicos aumentados de tamaño. Esqueleto torácico sin lesiones destructivas. Incidentalmente se identifica disminución de la densidad del parénquima hepático en forma difusa. Nódulo renal de 9 mm en el tercio medio del riñón izquierdo espontáneamente hiperdenso, no caracterizable en este estudio no contrastado.

IMPRESIÓN:
Foco de condensación basal derecha, sugerente de foco infeccioso. Mínimo derrame pleural derecho. Leve aumento de calibre del tronco arteria pulmonar, que pudiese traducir hipertensión pulmonar. Ateromatosis aortocoronaria y de troncos supraaórticos. Esteatosis hepática difusa. Nódulo hiperdenso renal izquierdo, parcialmente caracterizable en este estudio no contrastado.